Tomografía computada de tórax
Hallazgos: Examen limitado por adquisición en espiración. Ascenso del hemidiafragma izquierdo. Vía aérea principal permeable. No se observa focos de condensación ni nódulos pulmonares de morfología sospechosa. Cisura accesoria en el lóbulo superior izquierdo, como variante anatómica. Opacidades en banda y en vidrio esmerilado bibasales, posiblemente atelectásicas. No se observa derrame pleural. Tronco arterial pulmonar de calibre normal. Defectos de llene hipodensos y dilatación de las ramas de la arteria pulmonar para los segmentos basales del lóbulo inferior derecho compatibles con trombos, en este estudio no angiográfico. Otro defecto similar en la rama lingular. Corazón de tamaño conservado. Leve cantidad líquido pericárdico. Calcificaciones en arterias coronarias. Placas calcificadas parietales aórticas y en el origen de los troncos supraaórticos. Linfonodos mediastínicos e hiliares normales. Hernia hiatal, con ascenso de fondo y parte del cuerpo gástrico al tórax. No se observa lesiones óseas infiltrativas. Acentuados cambios degenerativos en columna vertebral, con incurvación escoliótica dorsal de convexidad derecha.
Impresión: Tromboembolismo pulmonar segmentario bilateral de aspecto agudo, sin signos de sobrecarga ventricular derecha. Hernia hiatal. Ateromatosis aortocoronaria.